INFORME DE TC DE TÓRAX
DESCRIPCIÓN DE HALLAZGOS: Tráquea y bronquios principales permeables. No se observan imágenes de condensación. Pequeño nódulo de 3 mm en el lóbulo medio. Imagen quística de 5 mm en el segmento lateral del lóbulo inferior derecho. Grandes vasos mediastínicos de calibre y trayecto conservado. El tronco de la arteria pulmonar mide 26 mm, la aorta ascendente 37 mm y la aorta descendente 23 mm, de diámetro mayor respectivamente. No se observan linfonodos mediastínicos ni hiliares aumentados de tamaño. Corazón de tamaño normal. Pericardio impresiona sin alteraciones. No se observa derrame pleural ni neumotórax. Pequeña hernia hiatal por deslizamiento. No se observan lesiones óseas traumáticas ni destructivas en el esqueleto óseo torácico.
IMPRESIÓN: Examen sin hallazgos significativos.